Hallazgos: Se obtuvo adecuada representación del territorio arterial pulmonar con la inyección de contraste endovenoso. El tronco y las ramas de la arteria pulmonar son permeables, de calibre conservado, sin evidencias de tromboembolismo. La aorta torácica es de calibre normal. Corazón de tamaño conservado, sin dilatación de ventrículo derecho. Las imágenes del cuello inferior muestran una gran adenopatía yugular interna izquierda de 32 mm. así como adenopatías supraclaviculares a izquierda, también hay ganglios patológicos en la región supraaórtica del mediastínico aunque no superan los 10 mm. Tráquea y bronquios principales permeables. Múltiples nódulos pulmonares bilaterales, redondos bien delimitados, los de mayor tamaño miden 10 mm. en lóbulo inferior derecho y lóbulo medio compatible con implantes secundarios. Reservorio de quimioterapia de pared torácica superior izquierda con extremo distal de catéter en vena cava superior. No se demostró lesiones óseas. Atelectasia bibasal.
Impresión diagnóstica: Múltiples nódulos pulmonares compatibles con implantes secundarios, adenopatías cervicales inferiores y supraclaviculares izquierdas en este mismo contexto.